TC de tórax
Descripción de hallazgos: Vía aérea central permeable. Engrosamiento y calcificación de las paredes bronquiales. Retículo subpleural y algunas bronquiolectasias por tracción en lóbulos inferiores. Leve engrosamiento septal en ambos ápices. Leve enfisema paraseptal y centro acinar. Nódulos sólidos subpleurales en todos los segmentos evaluables (al menos 10) de hasta 5 mm (imagen 71). Masa de partes blandas, de bordes espiculados e irregulares, con realce heterogéneo en el hilio del segmento anterior y con extensión a la apicoposterior del lóbulo superior izquierdo, contacta ampliamente de la pleura mediastínica, la cisura mayor en y en menor grado la pleura parietal. Mide aproximadamente 72 x 36 27 mm en los ejes transverso, anteroposterior y cefalocaudal respectivamente. Determina estrechamiento y amputación de la vena pulmonar superior izquierda, y la rama arterial y del bronquio para segmento anterior del lóbulo superior izquierda. Moderado hidroneumotórax izquierdo, con tubo de drenaje tipo pigtail de ellas en el receso costofrénico posterior, con leve engrosamiento y realce de la pleura parietal diafragmática. Se asocia a atelectasia pasiva parcial del lóbulo inferior izquierdo y la língula. Leve derrame pleural derecho. Leve dilatación de la aurícula izquierda. Calcificación de la arterias coronarias y del plano valvular aórtico. Leve derrame pericárdico. Grandes vasos mediastínicos de trayecto calibre normal. Placas ateroma cálcicas en arco aórtico, aorta descendente y troncos supraaórticos. No se observa adenopatías mediastínicas, hiliares ni axilares. Nódulos tiroideos hipodensos bilaterales de hasta 11 mm. No se observa lesiones óseas de aspecto agresivo. Cambios degenerativos multisegmentarios de la columna dorso lumbar.
Impresión: Masa de aspecto neoplásico en el hilio del lóbulo superior izquierdo, que compromete la vena pulmonar superior y el bronquio y arteria para el segmento anterior de lóbulo superior izquierdo. Moderado hidroneumotórax izquierdo con engrosamiento de la pleura diafragmática. Leve derrame pleural derecho. Pequeños nódulos pulmonares bilaterales de naturaleza indeterminada. Retículo subpleural y bronquielectasias por tracción, reflejando leve fibrosis de predominio en lóbulo inferiores. Leve enfisema pulmonar. Dilatación de la aurícula izquierda. Leve derrame pericárdico. Ateromatosis aortocoronaria y de troncos supraaórticos. Nódulos tiroideos bilaterales.